Informe de TC de tórax

Antecedentes clínicos:
Enfermedad de 2 vasos. Estudio preoperatorio.

Descripción de hallazgos:
Artefacto de movimiento que limita parcialmente la evaluación del parénquima pulmonar. Tráquea y bronquios principales permeables. Engrosamiento bronquial difuso. No se observan imágenes de condensación ni nódulos pulmonares sospechosos. Tenues opacidades subpleurales en porciones declives de ambos lóbulos inferiores, posiblemente por hipoventilación. Pericardio sin alteraciones. Distancia mínima de la pared posterior del esternón al pericardio de 9 mm. No se observa derrame pleural. Grandes vasos mediastínicos de calibre conservado. Aorta de calibre normal, con escasos calcificaciones parietales en la región sinusal, en arco y en la porción descendente. No se identifican calcificaciones parietales en la aorta ascendente tubular. Pequeñas placas ateromatosas calcificadas en origen de ambas arterias subclavias. Corazón de tamaño normal. Calcificaciones en vasos coronarios. No se identifican linfonodos mediastínicos aumentados de tamaño. Esqueleto torácico sin lesiones de aspecto infiltrativo ni destructivo evidentes. Nódulo en el plano dermo-epidérmico de la región axilar izquierda, parcialmente calcificado. Nódulo en el plano dermo-epidérmico de la región pectoral izquierda de 15 mm adyacente al pezón, que puede ser mejor caracterizado con ultrasonido.

Impresión diagnóstica:
Enfermedad ateromatosa aórtica. Leve ateromatosis aórtica de vasos supraaórticos.